HALLAZGOS: Árbol traqueo-bronquial principal permeable. No se observa condensación ni nódulos pulmonares sospechosos. Corazón de tamaño normal. Ateromatosis calcificada coronaria. Grandes vasos mediastínicos de trayecto y calibre normales. Linfonodos del mediastino superior persisten levemente aumentados de tamaño, miden hasta 9 mm y no presentan cambios significativos. Esqueleto torácico sin lesiones de aspecto infiltrativo ni traumático evidentes. Cambios degenerativos de la columna dorsolumbar. Nódulo tiroideo izquierdo hipodenso. Reservorio de quimioterapia en región pectoral derecha con extremo distal de catéter en vena cava superior.
IMPRESIÓN: Examen sin evidencias de diseminación intratorácica de primario conocido. Nódulo tiroideo izquierdo.